Hallazgos:
Árbol traqueobronquial principal permeable. Tubo endotraqueal ubicado a 30 mm de la carina. Escasas secreciones alrededor del tubo. Aumento de la extensión del derrame pleural derecho. Ha aparecido derrame pleural izquierdo moderado, sin signos de tabicación, asociados a atelectasias pasivas de ambos lóbulos inferiores. Grandes vasos mediastínicos de calibre y trayecto normales. Corazón de tamaño normal. Pericardio sin alteraciones. No se observan linfonodos mediastínicos aumentados de tamaño. Se ha instalado un catéter venoso central subclavio derecho con extremo distal en aurícula derecha y una sonda enteral con extremo distal en cámara gástrica. Fracturas costales derechas. Hernia hiatal con ascenso de la cavidad gástrica sin cambios. Nódulo tiroídeo izquierdo sin cambios. Linfonodo cervical inferior izquierdo levemente aumentada de tamaño, mide 10 mm.

Impresión:
Aumento del derrame pleural, actualmente bilateral, con atelectasia pasiva de ambos lóbulos inferiores. El resto del estudio no presenta cambios significativos con respecto a examen previo.